Informe de TC de tórax
Descripción de hallazgos: Examen técnicamente adecuado, con buena opacificación de la arteria pulmonar y sus ramas. No se observan defectos de llene en el árbol arterial pulmonar compatibles con trombos. Tronco de la arteria pulmonar de 20 mm de diámetro. Cámaras cardiacas de tamaño conservado, con relación VD/VI < 1. Placas de ateroma con calcificaciones en la aorta y vasos arteriales supraaórticos. Grandes vasos mediastínicos sin otras alteraciones. No se observan linfonodos mediastínicos aumentados de tamaño. Superficies pleurales y pericardio sin alteraciones. Árbol traqueo-bronquial principal permeable. Pulmones adecuadamente insuflados, sin imágenes de condensación ni nódulos sospechosos. Densidades en vidrio esmerilado subpleurales posteriores, posiblemente en contexto de hipoinsuflación. Leve engrosamiento bronquial bilateral. Calcificaciones en el lóbulo tiroideo derecho. Múltiples imágenes nodulares hepáticos hipodensos, el mayor mide 19 mm en el lóbulo izquierdo. Nódulo hipodenso pancreático de 25 mm.
Impresión: Examen sin evidencias de tromboembolismo pulmonar. Ateromatosis cálcica de la aorta y de los vasos supraaórticos. Nódulos hipodensos hepáticos y pancreático. Se sugiere estuidiar en forma dirigida. Calcificaciones tiroideas.